Descripción de hallazgos:
Vía aérea principal permeable. Leve engrosamiento de intersticio axial y de algunos septos en forma bilateral. Opacidades de relleno alveolar irregulares en el lóbulo inferior izquierdo asociado a algunos signos de disminución de volumen. Pequeños focos de enfisema paraseptal bilateral, mayor a derecha. Algunos nódulos pulmonares bilaterales de hasta 5 mm. Derrame pleural leve a izquierda y laminar a derecha. Pequeños focos de engrosamiento pleural nodular parcialmente calcificados en el ápice derecho. Nódulo calcificado de aproximadamente 20 mm en el segmento superior del lóbulo inferior derecho que puede corresponder a broncocele. Aorta torácica permeable, con extensas placas de ateroma parietales calcificadas y una dilatación sacular de aproximadamente 12 mm lateral izquierda a nivel del istmo. Tronco de la arteria pulmonar de calibre normal. Corazón levemente aumentado de tamaño, con crecimiento de ambas aurículas. Calcificaciones de arterias coronarias y en plano valvular aórtico. Linfonodos mediastínicos de tamaño normal. Nódulo sólido en el plano adiposo subcutáneo axilar inferior a derecha. Pequeña hernia hiatal por deslizamiento.

Impresión:
Focos de relleno alveolar en el lóbulo inferior izquierdo. Leve derrame pleural izquierdo y laminar a derecha. Minimo enfisema pulmonar. Pequeños nódulos pulmonares de naturaleza indeterminada. Algunos signos de edema intersticial pulmonar. Ateromatosis cálcica aórtica y de arterias coronarias. Pequeño aneurisma sacular del istmo aórtico. Cardiomegalia leve con crecimiento biauricular. Nódulo sólido subcutáneo axilar derecho, se podria caracterizar con ultrasonido.